TC DE TÓRAX
DESCRIPCIÓN DE HALLAZGOS: Traquea y bronquios permeables. Aumento del tamaño de la masa residual en mediastino anterior y a izquierda, que actualmente mide 6 x 4,5 cm. de diámetro. Ha aparecido masa mediastino anterior, hacia derecha, de 3.9 x 2 cms de diámetro. Masa superior derecha de 4,6 x 3,4 cm de diámetro en relación a la cadena mamaria interna. En el hemitórax inferior izquierdo, por posterior se observa una gran masa extrapulmonar que mide 12.2 x 8.8 cms de diámetro que desplaza el parénquima del pulmón adyacente provocando atelectasia pasiva de éste. El nódulo pulmonar ubicado en el segmento superior del lóbulo inferior izquierdo no presenta variaciones significativas. Engrosamiento pericárdico en la región apical sin cambios significativos y derrame pericárdico de escasa cuantía. Corazón y grandes vasos de tamaño y configuración normal. Suturas metálicas esternales. Barra de estabilización de la columna en la región inferior y resección costal inferior izquierda.
IMPRESIÓN DIAGNÓSTICA: Masas mediastínicas anteriores residuales que aumentan de tamaño en relación a examen previo. Localizaciones secundarias en cadena mamaria interna derecha y base del hemitórax izquierdo. Nódulo pulmonar en el lóbulo inferior izquierdo con cambios mínimos al comparar con estudios previos.